INFORME DE TC DE TÓRAX
HALLAZGOS: Examen técnicamente adecuado, con buena opacificación de la arteria pulmonar y sus ramas. Defectos de llene centrales en el origen de las ramas para segmento basal posterior del lóbulo inferior derecho y en ramas subsegmentarias para el segmento superior de la língula. No se observan otros defectos de llene en los restantes segmentos del árbol arterial pulmonar sugerentes de trombos. Tronco de la arteria pulmonar de 28 mm de diámetro. Cámaras cardiacas de tamaño conservado, con relación VD/VI < 1. Ateromatosis coronaria. No se observa derrame pericárdico. Grandes vasos mediastínicos de calibre conservado. Ateromatosis parcialmente calcificada en el arco aórtico y troncos supraaórticos. Engrosamiento parietal circunferencial estenosante de aspecto neoplásico del esófago proximal de aproximadamente 50 mm de longitud que contacta la pared posterior de la tráquea, presentando a nivel de T3 una fístula tráqueo-esofágica de 3 mm de diámetro. Esta lesión se asocia a la presencia de una colección hidroaérea paraesofágica derecha de 22 x 18 x 37 mm que se comunica con el lumen esofágico. Adenopatías mediastínicas bilaterales de hasta 20 mm en el grupo subcarinal. Vía aérea principal permeable con secreciones en tráquea y bronquios principales. Atelectasias subsegmentarias bibasales, de predominio izquierdo. Granuloma calcificado a 5 mm en el lóbulo superior derecho. No se aprecia derrame pleural. Esqueleto torácico sin evidencia de lesiones infiltrativas. Cambios degenerativos multisegmentarios de la columna dorsolumbar. Nódulos tiroideos bilaterales de hasta 9 mm a izquierda. Conglomerado de adenopatías cervicales bajas derechas adyacente a los vasos cervicales ipsilaterales de 20 x 15 mm.
IMPRESIÓN DIAGNÓSTICA: Hallazgos compatibles con tromboembolismo pulmonar agudo bilateral, según lo descrito, sin signos de sobrecarga ventricular. Lesión de aspecto neoplásico del esófago proximal que contacta la pared posterior de la tráquea determinando una fístula traqueo-esofágica a nivel de T3, asociada a una colección hidroaérea paraesofágica derecha y adenopatías cervicales bajas derechas y mediastínicas bilaterales. Ateromatosis aortocoronaria y de vasos supraaórticos.